INFORME DE TC DE TÓRAX

DESCRIPCIÓN DE HALLAZGOS:
Vía aérea principal permeable. Pulmones sin imágenes de condensación ni nódulos sospechosos. Superficies pleurales y pericardio sin alteraciones. Grandes vasos mediastínicos de calibre conservado. Corazón de tamaño normal. No se observa linfonodos mediastínicos aumentados de tamaño. No se identifican lesiones óseas destructivas en el esqueleto torácico. Masas polilobuladas exofíticas hipercaptantes en el polo superior de ambos riñones, concordantes con el antecedente clínico.

IMPRESIÓN:
Sin evidencia de diseminación al tórax.